Tomografía computada de tórax

Hallazgos:
Árbol traqueo-bronquial principal permeable. En el segmento posterior del lóbulo inferior izquierdo persiste una lesión cavitada de 5.3 x 3,5 cm, de contornos irregulares, que contacta con la superficie mediastínica de la pleura, y tiene broncograma en su interior. Además la lesión está cavitada, con comunicación con el árbol bronquial. La superficie interna del área cavitada es irregular y la pared mide hasta 10 mm. Tenue vidrio esmerilado periférico. Al comparar con estudio anterior la lesión de similar mayor tamaño, pero con sus contornos parcialmente delimitados, lo que impresiona estar dado por una reacción del parénquima adyacente. Pequeño nódulo de 2 mm en el segmento lingular inferior. Pleura y pericardio sin alteraciones. Corazón de tamaño conservado. Grandes vasos mediastínicos de trayecto y calibre dentro de límites normales. El tronco de la arteria pulmonar mide 25 mm y la aorta ascendente mide 26 mm. No se identifican linfonodos mayores a 10 mm. No se observan lesiones óseas destructivas.

Impresión:
Lesión cavitada persistente en el segmento posterior del lóbulo inferior izquierdo. Si bien pudiera corresponder a una lesión inflamatoria, el diagnóstico diferencial incluye la posibilidad de una lesión neoplásica y un transtorno linfoproliferativo. Se sugiere considerar estudio histológico.